Tomografía computada de tórax

Hallazgos:
Árbol traqueo-bronquial principal permeable. Pulmones hiperinsuflados, con alteración de su estructura secundaria a extenso enfisema paraseptal y centrolobulillar. Destaca la presencia de bulas en ambos ápices, de mayor tamaño a derecha, que miden hasta 96mm. Además, se observa opacidad en vidrio esmerilado bibasal, con algunas bronquiolectasias. Nódulo de 5 mm en segmento apical del LSD, que podría corresponder a impactación mucosa bronquial. Engrosamiento pleural focal plana en el aspecto posterior del tercio superior del hemitórax izquierdo, que mide 5mm. No identifico derrame pleural. Grandes vasos mediastínicos sin alteraciones. Calcificación parietal de aorta descendente y abdominal. Se observan linfonodos prevasculares, paratraqueales derechos superiores e inferiores, subcarinales y esofágicas menores a 10mm. Linfonodo de 12 mm parcialmente calcificado en hilio pulmonar derecho. Corazón de tamaño normal

Impresión:
Severo enfisema pulmonar, con bulas apicales bilaterales. Pequeño nódulo pulmonar del LSD, inespecífico. Placa pleural izquierda. Ateroesclerosis aortica.